TC DE TÓRAX

HALLAZGOS:
Examen limitado por artefacto de movimiento respiratorio. Árbol traqueo-bronquial principal permeable, el lumen de la tráquea y ambos bronquios principales parcialmente ocupado por secreciones.. Atelectasias basales bilaterales. Derrame pleural bilateral moderado a severo, mayor a derecha. Opacidades en vidrio esmerilado parcheadas, bilaterales, de distribución peribroncovascular, asociado a engrosamiento septal interlobulillar y áreas de relleno alveolar que han aumentado respecto a estudio previo. Persiste las opacidades reticulares y bronquiolectasias por tracción en la base derecha. Pequeños quistes pulmonares del LM de 8 mm y de LSD de 6 y 12 mm. Superficie pericárdica sin alteraciones. Corazón de tamaño aumentado, a expensas de aurículas, sin cambios. Tronco de la arteria pulmonar mide 26 mm. Marcapasos pectoral derecho con electrodos en aurícula y ventrículo derechos. Grandes vasos mediastínicos de trayecto y calibre normales. Discreta ateromatosis aórtica y de vasos supraaórticos. No se observan linfonodos mediastínicos aumentados de tamaño. Linfonodos calcificados subaórtico e hiliar izquierdo. Esqueleto torácico sin lesiones traumáticas ni infiltrativas evidentes. Catéter venoso subclavio izquierdo, con extremo distal en vena cava superior. Sonda enteral avanzada a estómago.

IMPRESIÓN:
Focos de relleno alveolar bilaterales parcheados, que han aumentado con respecto a estudio previo, con aspecto de focos neumónicos. Signos de edema pulmonar intersticial. Ocupación parcial del lumen de la tráquea y bronquios principales por secreciones. Moderado a severo derrame pleural bilateral y atelectasias pasivas. Cardiomegalia.